Hallazgos: Árbol traqueo-bronquial principal permeable. Pulmones sin imágenes de condensación ni nódulos sospechosos. Bandas atelectásicas subsegmentarias en lóbulo medio y língula. Opacidades reticulares basales bilaterales que pueden traducir fenómenos hipoventilatorios. Superficies pleurales y pericardio sin alteraciones. Corazón de tamaño normal. Origen común del tronco braquiocefálico y carótida común izquierda como variante anatómica. Resto de los grandes vasos mediastínicos de trayecto y calibre normales. No se observan linfonodos mediastínicos aumentados de tamaño. Esqueleto torácico sin lesiones traumáticas ni infiltrativas evidentes.
Impresión diagnóstica: Examen sin hallazgos de significado patológico.